Informe de TC de tórax
Descripción de hallazgos: Vía aérea principal permeable. Atelectasias subsesgmentarias bibasales, de predominio en los segmentos basales anteromedial y lateral del lóbulo inferior izquierdo. No se observan nódulos sospechosos. No se identifica derrame pleural ni neumotórax. Corazón de tamaño normal. No se observa derrame pericárdico. Grandes vasos mediastínicos permeables y de calibre normal. No se observan linfonodos mayores de 10 mm. No se identifican lesiones óseas de aspecto agresivo. Hígado de forma y tamaño normales, con disminución difusa de su densidad, de predominio en el lóbulo derecho. Clips en el lecho vesicular.
Impresión: Atelectasias subsegmentarias basales bilaterales. Esteatosis hepática.